Informe de TC de tórax
Hallazgos: Árbol traqueo-bronquial principal permeable. Dilatación traqueal difusa de hasta 36 mm, con algunos divertículos, asociado a dilatación de los bronquios principales de hasta 24 mm medido en el bronquio intermedio. Engrosamiento parietal bronquial y bronquiectasias cilíndricas y varicosas en el lóbulo inferior izquierdo. No se observan imágenes de condensación ni nódulos. Opacidades en vidrio esmerilado peribroncovasculares en el lóbulo inferior izquierdo. Superficies pleurales y pericardio sin alteraciones. Corazón de tamaño normal. Grandes vasos mediastínicos de trayecto y calibre normales. Placas ateromatosas con calcificaciones en aorta y vasos supraaórticos. No se observan linfonodos mediastínicos aumentados de tamaño. Esqueleto torácico sin lesiones traumàticas ni destructivas evidentes. . Nódulo hipovascular tiroideo derecho de 17 mm.
Impresión: Traqueobronquiomegalia. Engrosamiento parietal bronquial bilateral, con bronquiectasias en el lóbulo inferior izquierdo, asociado a opacidades en vidrio esmerilado, que pueden estar en contexto inflamatorio infeccioso. Ateromatosis aortica y de vasos supraaórticos. Nódulo tiroideo derecho que se sugiere estudiar con ecografìa. .